Tomografía computada de tórax
Hallazgos: Examen técnicamente adecuado, con buena opacificación de la arteria pulmonar y sus ramas. No se observa defectos de llene en el árbol arterial pulmonar compatibles con trombos. Tronco de la arteria pulmonar de 24 mm de diámetro. Cámaras cardiacas de tamaño conservado, con relación VD/VI < 1. Pericardio fino, Leve ateromatosis parcialmente calcificada aórtico y de los vasos supraórticos. Tortuosidad de los troncos supraaórticos. No se observan linfonodos mediastínicos aumentados de tamaño. No se observa derrame pleural. Árbol traqueo-bronquial principal permeable. Se ha retirado cánula de traqueostomia. Discreta dilatación bronquial cilíndrica bibasal. Opacidades en vidrio esmerilado parcheadas bilaterales difusas, asociadas a bandas parenquimatosas, sin focos de condensación. Acuñamiento anterior leve de los cuerpos vertebrales D11 y D12 sin cambios.
Impresión: Examen sin evidencias de tromboembolismo pulmonar. Disminución de la neumonía multifocal bilateral, el compromiso pulmonar actualmente corresponde a vidrio esmerilado. Ateromatosis aortica. Resto del estudio sin cambios.